Hallazgos:
Se logra adecuado contraste a nivel de arteria pulmonar y sus ramas segmentarias. En relación a las arterias para los segmentos basales posterior y lateral izquierdo, se identifica trombo, con aumento de calibre del vaso. Arteria pulmonar de calibre normal, mide hasta 20 mm de diámetro máximo. La relación ventrículo derecho - ventrículo izquierdo es menor a 1 y no se observa desviación del tabique interventricular hacia la izquierda. Aorta torácica, troncos arteriales supra aórticos y arteria pulmonar de calibre normales y permeables. Corazón aumentado de tamaño, sin derrame pericardico. Árbol tráqueo-bronquial principal de calibre normal y permeable. Pulmones regularmente insuflados, sin nódulos evidentes, con signos de hipoventilación y artefacto de movimiento. Vidrio esmerilado y pequeñas condensaciones basal izquierdo, que pudiera estar dentro del contexto de infarto pulmonar. Moderado derrame pleural a derecha y leve a izquierda. No se identifica neumotórax. No se observa linfonodos mediastínicos mayores a 10 mm.

Impresión:
Tromboembolismo pulmonar de los segmentos posterior y lateral basal izquierdo, sin signos de sobrecarga ventricular derecha. Moderado derrame pleural derecho y leve izquierdo. Cardiomegalia. Foco de vidrio esmerilado y pequeñas áreas de condensación, basal izquierdo, sugerente de infarto pulmonar en evolucion.